TC de tórax
Hallazgos: Imágenes de enfisema centroacinar y paraseptal en ambos pulmones en los lóbulos superiores. Hacia los lóbulos inferiores el compromiso es más extenso y con aspecto de enfisema panacinar. En ambos pulmones se identifican numerosos nódulos pulmonares calcificados no mayores de 2 a 3 mm de diámetro. En el segmento apical del lóbulo superior derecho se observa una densidad plana con un componente lineal y plano, sin embargo hacia sus extremos adquiere una configuración más bien nodular y sus contornos se observan mal definidos. El árbol traqueobronquial principal se observa permeable. Las cámaras cardiacas se observan de tamaño normal. Algunas placas calcificadas en las paredes aórticas. En mediastino medio se observan algunos linfonodos paratraqueales todos menores de 10 mm de diámetro en el eje menor. No se observa derrame pleural.
Impresión diagnóstica: Enfisema pulmonar. Densidad focal plana en el lóbulo superior derecho. Posiblemente corresponde a lesión benigna, sin embargo por el componente nodular descrito y por el antecedente tabáquico se sugiere controlar. Ateromatosis cálcica aórtica.